Hallazgos: Tubo traqueal bien posicionado. Árbol traqueo bronquial principal permeable, de calibre conservado. Respecto a tomografía computada previa ha disminuido el derrame pleural derecho, que se presenta hiperdenso por componente hemático y con algunas burbujas aéreas, se ha instalado dos drenajes, uno dirigido hacia dorsal a nivel del tercio medio del hemitórax derecho y otro hacia el vértice ipsi lateral. Condensación atelectásica basal posterior izquierda. Neumotórax derecho de leve cuantía, distribuido hacia anterior a nivel del seno costofrénico. Sonda enteral por esófago torácico, con su extremo distal a nivel del esófago distal. Dos vías venosas centrales por vía subclavia izquierda, y yugular izquierda, con extremo distal a nivel de vena cava superior. Corazón de tamaño normal. No hay alteraciones pericárdicas.
Impresión diagnóstica: Disminución del derrame pleural derecho. Atelectasia parcial de lóbulo inferior izquierdo.